TOMOGRAFÍA COMPUTADA DE TÓRAX
HALLAZGOS: Tráquea y bronquios principales permeables. Parénquima pulmonar de volumen conservado, persiste opacidad periférica aplanada del lóbulo medio, sin cambios con respecto a la tomografía previa, mide aproximadamente 25 mm de diámetro mayor. No observo nuevas opacidades pulmonares. Superficies pleurales, pericardio sin alteraciones. Corazón y grandes vasos de calibre y trayecto normal. No hay adenopatías mediastínicas. No observo lesiones óseas destructivas.
IMPRESIÓN: Lesión posiblemente residual del lóbulo medio, que no ha variado significativamente.